Tomografía computada de tórax
Hallazgos: Medidas de la aorta: Segmento Medida (mm) Anillo valvular aórtico 27 Porción sinusal 37 Unión sino-tubular 28 Aorta ascendente proximal 32 Aorta ascendente distal 34 Arco aórtico transverso 34 Arco aórtico distal 33 Istmo 35 Aorta descendente 35 Aorta infradiafragmática 27 Aorta a la altura del tronco celíaco 26 Aorta a la altura de la arteria mesentérica superior 26 Aorta a la altura de las arterias renales 20 Placas de ateroma mixtas, algunas de superficie irregular predominantemente en el arco aórtico y porción descendente de la aorta torácica. No se identifican segmentos aneurismáticos ni signos de hematomas parietales. Marcada tortuosidad de la aorta torácica. Troncos supraaórticos con secuencia de origen convencional, presentan ateroma en sus segmentos proximales, y son tortuosos, sin evidencia de estenosis significativa. Tronco de la arteria pulmonar de 34 mm de diámetro. Corazón de tamaño normal. Ateromatosis cálcica de arterias coronarias. Moderada esclerosis calcificada de la válvula aórtica. No se observan linfonodos mediastínicos aumentado de tamaño. No se identifica derrame pleural. Pericardio sin alteraciones. Árbol traqueo-bronquial principal permeable. No presenta de condensación ni nódulos mayores de 4 mm. Esqueleto óseo torácico sin lesiones destructivas ni infiltrativas.
Impresión diagnóstica: Estudio sin evidencias de dilatación aneurismática de la aorta torácica, la cual es tortuosa al igual que los troncos supraaórticos. Ateromatosis de aorta y arterias coronarias. Signos de hipertensión pulmonar. Esclerosis de válvula aórtica.